Informe de TC de tórax

Hallazgos:
Vía aérea principal permeable. Marcado ascenso del hemidiafragma derecho, que determina atelectasia del lóbulo medio y parte del lóbulo inferior derecho. Algunas opacidades de relleno alveolar peribroncovasculares en los lóbulos inferiores, algo mayor a izquierda. Derrame pleural bilateral laminar. Grandes vasos del mediastino permeables y de calibre conservado. Placas ateromatosas parcialmente calcificadas aórticas y en vasos supraaórticos. Corazón de tamaño normal, desplazado hacia la izquierda. No se observa derrame pericárdico. Calcificaciones coronarias. No se observa linfonodos mediastínicos mayores de 10 mm. Catéter central derecho con extremo distal en vena en vena cava superior. Esqueleto torácico sin lesiones destructivas.

Impresión:
Ascenso diafragmático derecho, que puede estar dado por parálisis diafragmática. Pequeños focos de relleno alveolar bibasales y derrame pleural laminar bilateral. Ateromatosis aortocoronaria.